TC de tórax

Antecedentes:
Neoplasia rectosigmoidea. Control. Se compara con tomografía de abril de 2018.

Hallazgos:
Tráquea y bronquios permeables. Los nódulos pulmonares han disminuido levemente de tamaño p.ej. El nódulo del lóbulo superior izquierdo adyacente a la cisura mayor que medía 21 mm, mide 19 mm (imagen 152), un nódulo del lóbulo inferior izquierdo que medía 20 mm, mide 18 mm (imagen 231). Un nódulo del lóbulo superior derecho de 11 mm, mide 8 mm en este control (imagen 90). No aparecido otros nódulos. No se observa derrame pleural. Aorta torácica y arteria pulmonar de calibre conservado. Vía venosa en vena cava superior. Corazón de tamaño normal. No se observan adenopatías mediastínicas. Linfonodos hiliares levemente aumentados de tamaño, impresionan sin variaciones. Linfonodos cervicales inferiores y axilares normales. Estructura ósea sin lesiones.

Impresión:
Leve disminución de tamaño de los nódulos pulmonares. Linfonodos hiliares bilaterales levemente aumentados de tamaño, sin cambios.